Tomografía computada de tórax
Descripción de hallazgos: La aorta ascendente mide 3.1 cm de diámetro mayor. El arco aórtico se observa elongado, mide 1.9 cm en la parte más alta. A nivel del istmo aórtico se observa tortuosidad y disminución abrupta del calibre vascular alcanzando un diámetro de 8 mm aproximadamente. Distal a este punto la aorta se observa dilatada con un diámetro de 3.8 cm. Las arterias intercostales inmediatamente distales a la estenosis descrita se visualizan dilatadas y ambas se comunican con las arterias subclavias, a modo de colaterales. Ambas arterias mamarias se observan también dilatadas y hay circulación colateral inferior diafragmática. La aorta descendente en la región media y distal es de calibre y morfología normal. Corazón de tamaño normal. Vascularización pulmonar conservada. Tráquea y bronquios principales permeables y de calibre normal. No se observan focos de condensación ni nódulos. Superficies pleurales normales.
Impresión: Moderada coartación aórtica a nivel del istmo con colaterales intercostales y en las cadenas mamarias. Dilatación de aorta descendente proximal.